TC de tórax
Hallazgos: Calcificaciones parietales del cayado aórtico, origen del tronco braquiocefálico y aorta descendente. No se identifica placas de ateroma calcificadas en relación a la aorta descendente. La aorta ascendente es de calibre normal, respecto a su aspecto libre presenta una distancia mínima de 34 mm respecto a la pared torácica anterior. El resto de los grandes vasos mediastínicos son de trayecto y calibre normales. Corazón de tamaño aumentado. Ateromatosis cálcica de arterias coronarias. No se observa derrame pleural. Pericardio sin alteraciones. No se observa linfonodos mediastínicos aumentados de tamaño. Árbol tráqueo bronquial principal permeable. Discreta dilatación bronquial mayor hacia las bases. No se observa focos de condensación. Atelectasias subsegmentarias bibasales. Leve cantidad de enfisema paraseptal en ambos lóbulos superiores. Esqueleto torácico sin lesiones traumáticas ni destructivas.
Impresión: Ateromatosis cálcica aorto-coronaria, en los segmentos descritos. Cardiomegalia. Enfisema pulmonar.